TC de tórax

Hallazgos:
Examen técnicamente adecuado, con buena opacificación de la arteria pulmonar y sus ramas. No se observan defectos de llene en el árbol arterial pulmonar compatibles con trombos. Tronco de la arteria pulmonar de 31 mm de diámetro. Dilatación de la aorta ascendente de hasta 37 mm y en su porción descendente de hasta 40 mm inmediatamente distal a la emergencia de la subclavia izquierda, determinando imagen de pseudocoartación, con disminución progresiva a distal. Elongación de la aorta descendente. Leve ateromatosis parcialmente calcificada del arco. Cámaras cardiacas de tamaño conservado, con relación VD/VI < 1. Engrosamiento de velos mitrales. Calcificaciones coronarias. No se observa derrame pericárdico. No se observan linfonodos mediastínicos aumentados de tamaño. Superficies pleurales sin alteraciones. Árbol traqueo-bronquial principal permeable. Leve dilatación bronquial cilíndrica en LII y língula. Tenues opacidades en vidrio esmerilado parcheadas bilaterales de distribución predominantemente periférica, que compromete todos los lóbulos pulmonares. No se observa imágenes de condensación. Atelectasia parcial del LII y subsegmentaria lingular, con marcado ascenso del hemidiafragma izquierdo, asociado a bronquielectasias. No se observa lesiones óseas de aspecto agresivo. Anquilosis parcial del sexto y séptimo arco costal izquierdo. Espondilosis dorsal mulitsegmentarias. En el polo renal superior izquierdo se identifica una lesión exofítica anterior, heterogénea y con pequeñas calcificaciones, que mide 47 x 38 mm aproximadamente. Cicatrices en polo inferior renal izquierdo.

Impresión diagnóstica:
Sin evidencias de tromboembolismo pulmonar. Hallazgos concordantes con neumonía multifocal por COVID-19 en resolución. Atelectasia parcial del LII. Dilatación de la aorta descendente y, en menor medida, ascendente. Leve dilatación de la arteria pulmonar. Ateromatosis aortocoronaria. Masa renal izquierda de aspecto neoplásico.